Informe de TC de tórax

Hallazgos:
Árbol tráqueo-bronquial principal permeable. Pulmones bien insuflados. En ambos campos pulmonares se ve micronodulos de distribución perilinfática, agrupados en dos focos nodulares a nivel del LSD. Calcificación severa de válvula aortica, minima calcificación del arco aortico. Aorta en porcion sinusal de 3,6 cms. de diámetro. Diámetro máximo de aorta ascendente 4,5 cms Arco aortico de calibre hasta 2,4 cms, no presenta calcificaciones. Aorta descendente de 2,4 cms sin calcificaciones. No se ve adenopatías mediastinicas. Cardiomegalia, el ápex cardiaco se encuentra en contacto a pared torácica lateral y no con área retroesternal. Plano adiposo retroesternal preservado, sin contacto a estructuras vasculares. Pericardio fino, no calcificado.

Impresión:
Esclerosis severa valvular aortica Significativa dilatación de aorta ascendente Cardiomegalia. Patrón micronodular difuso pulmonar, entre sus causas considerar sarcoidosis.